Tomografía computada de tórax
Antecedentes: Endoprótesis de aorta abdominal en control.
Descripción de hallazgos: Aorta torácica con placas de ateroma parietales, algunas de contorno irregular en el cayado y aorta descendente. La aorta ascendente mide 41 mm, el cayado aórtico 34 mm y la aorta descendente 32 mm. El nacimiento de las arterias coronarias es normal. Troncos supraaórticos permeables y calibre conservado. Arterias vertebrales visibles normales. Arteria pulmonar de calibre conservado, mide 28 mm. Corazón de tamaño normal. No se observan adenopatías hiliares o mediastínicas. Tráquea y bronquios permeables. Escasas secreciones en la tráquea. Leve dilatación bronquial cilíndrica en los segmentos basales de los lóbulos inferiores. No se observan focos de condensación o nódulos mayores de 3 mm. No se observa derrame pleural. Estructura ósea sin lesiones.
Impresión: Leve dilatación de aorta ascendente. Aterosclerosis aórtica.